Informe de TC de tórax

Hallazgos:
Vía aérea principal permeable. Engrosamiento difuso de las paredes bronquiales. No se observa focos de condensación. Algunas densidades en banda y en vidrio esmerilado bibasales, en zonas gravitatorio dependientes. No se identifica nódulos de carácter sospechoso. Tenue patrón de atenuación en mosaico pulmonar bilateral, con menor calibre de las estructuras vasculares en las áreas de menor densidad. Dilatación de la arteria pulmonar, mide 41 mm. Calcificaciones parietales aórticas. Corazón aumentado de tamaño, con dilatación del VI. Calcificaciones en arterias coronarias extensas. No se observa derrame pericárdico. Linfonodos mediastínicos de tamaño normal. No se observa derrame pleural ni neumotórax. Sin lesiones óseas de carácter agresivo. Secuelas de fracturas costales bilaterales.

Impresión:
Bandas parenquimatosas bibasales, impresionan de aspecto hipoventilatorio. Signos de hipertensión pulmonar. Atenuación en mosaico pulmonar bilateral, que pudiera estar en contexto de enfermedad de la vía aérea pequeña o de hipertensión pulmonar. Dilatación ventricular izquierda. Ateromatosis aortocoronaria.